TC de tórax
Descripción de hallazgos: Tubo traqueal con su extremo distal insinuado en bronquio fuente derecho. Condensación bilateral, en los segmentos basales posteriores bilaterales. Resto de parénquima pulmonar de transparencia conservada. Vía venosa central subclavia derecha con extremo distal en vena cava superior. No observo neumotórax.